TC de tórax
Hallazgos: Árbol traqueo bronquial principal permeable. Pulmones adecuadamente insuflados. En lóbulo inferior izquierdo se observa un foco de relleno alveolar periférico que contacta la pleura posterior, marginado por múltiples opacidades en vidrio esmerilado centrolobulillares, las que también son visibles en focos distribuidos en LID, LSD y LSI. Minimo derrame pleural izquierdo. Pericardio sin alteraciones. Corazón de tamaño normal. Grandes vasos mediastínicos de trayecto y calibre normales. El tronco de la arteria pulmonar mide 22 mm y el tronco de la aorta mide 29 mm. Adenopatía paratraqueal inferior izquierda de 12 mm. Esqueleto torácico sin alteraciones.
Impresión: Foco de relleno alveolar en LII asociado a opacidades centrolobulillares bilaterales, plantea como primera posibilidad lesiones de naturaleza inflamatoria-infecciosa. Adenopatía mediastínica.